TC de tórax
Antecedentes: Tumor maligno del ovario, seguimiento. No se cuenta con tomografías previas.
Descripción de hallazgos: Vía aérea principal permeable. No se observa focos de condensación ni nódulos pulmonares. Banda atelectásica en el lóbulo medio. No se observa derrame pleural. Superficie pleural lisa. Grandes vasos mediastínicos permeables y de calibre conservado. Corazón de tamaño normal. No se observa derrame pericárdico. No se identifica adenopatías. No se observa lesiones óseas traumáticas o destructivas.
Impresión: Sin evidencia de diseminación secundaria.